Informe de TC de tórax
Hallazgos: Árbol tráqueo-bronquial principal permeable. Pared traqueal engrosada en forma difusa, mide hasta 4 mm de grosor. Aparece zona de estenosis en pared traqueal anterior, en su tercio proximal, comprometiendo fundamentalmente la porción cartilaginosa con una extensión de al menos 4 cm de longitud y alcanzando un diámetro mínimo de 5 mm en corte axial. Grandes vasos mediastínicos de trayecto y calibre normal. Pulmones bien insuflados, con opacidad en banda en LSI que pudiese corresponder a una atelectasia o lesión cicatricial. No se observa derrame pleural. No se observa linfonodos mediastínicos aumentados de tamaño. Corazón de tamaño normal. Drenaje de rama derecha de vena pulmonar superior en vena cava superior, adyacente en cayado de vena ácigos.
Impresión: Disminución del engrosamiento de la pared traqueal con respecto a examen previo de Enero de 2013. Zona de estenosis en la pared traqueal anterior, en su tercio proximal, que alcanza un diámetro mínimo de 5 mm en corte axial. Drenaje venoso anómalo parcial pulmonar derecho. Atelectasia LSI.